TC DE TÓRAX

HALLAZGOS:
Se comparan los nódulos ubicados en los siguientes segmentos (medida previa en paréntesis) Superior del lóbulo inferior derecho: 3 mm (3 mm). Superior del lóbulo inferior izquierdo: 3 mm (3 mm). Granulomas calcificados bilaterales. No se observan focos de condensación pulmonar. Superficies pleurales normales. Grandes vasos de configuración y calibre conservado. Corazón de tamaño normal. Linfonodos hiliares y mediastínicos sin alteración. No se observan adenopatías cervicales.

IMPRESIÓN:
Nódulos pulmonares sin cambios al comparar con estudio anterior.